HALLAZGOS: Se observa reservorio de quimioterapia ubicado en hemitórax superior derecho, ingresando catéter por vena subclavia derecha y con extremo distal en vena cava superior. Se logra adecuada opacificación de arteria pulmonar a nivel de su tronco y de sus ramas principales, la cual se observa de calibre normal, midiendo hasta 2.7 cms., sin defectos de llene endoluminales a nivel de sus segmentos principales ni a nivel periférico. Relación ventrículo derecho y ventrículo izquierdo menor a uno. Vasos supra aórticos de calibre y distribución normal. No se observan linfonodos mediastínicos mayores de 10 mm. Remante de timo normal para la edad. Corazón de tamaño normal. Árbol traqueo bronquial permeable. Campos pulmonares adecuadamente expandidos, no se identifican imágenes sugerentes de condensaciones. Engrosamiento pleural, no nodular, con confluencia de estructuras vasculares, sugerente de pequeña atelectasia redonda. No observo signos de neumotórax ni de derrame pleural. Vena cefálica derecha prominente, con incremento del tejido adiposo circundante.
IMPRESIÓN: Examen negativo para TEP.